Tomografía computada de tórax

Hallazgos:
Árbol traqueo-bronquial principal permeable. No se observan imágenes de condensación ni nódulos. Superficies pleurales y pericardio sin alteraciones. Corazón de tamaño normal. Ateromatosis de arterias coronarias. Grandes vasos de calibre y trayecto conservado. Placas de ateroma calcificadas en la pared del arco aórtico y aorta descendente. No se observan adenopatías mediastínicas. Pequeña hernia diafragmática posterior derecha. No se observa lesiones óseas infiltrativas evidentes. Ginecomastia bilateral.

Impresión:
Examen sin evidencias de diseminación torácica. Ateromatosis aortocoronaria.